INFORME DE TC DE TÓRAX
HALLAZGOS: Contraste subóptimo de la arteria pulmonar y sus ramas y artefacto por movimiento respiratorio y cardíaco; en estas condiciones, se observa un defecto de llenado central en la rama para el segmento apical del lóbulo superior derecho compatible con trombo. Tronco de la arteria pulmonar de calibre normal. Corazón de tamaño conservado. No se observa derrame pericárdico. Aorta permeable de calibre normal. No se observaron adenopatías ni derrame pleural. Ascenso diafragmático derecho. Vía aérea principal permeable. Leve dilatación bronquial cilíndrica bilateral. Focos de condensación parcheados que comprometen todos los lóbulos pulmonares, con cierto predominio periférico y mayores en las bases, asociados a opacidades en parche en vidrio esmerilado y en empedrado, también en todos los lóbulos, estas últimas son mayores de la región medio superiores . La estimación visual del compromiso es de aproximadamente 50% parénquima pulmonar. Sin lesiones óseas de carácter agresivo.
IMPRESIÓN: Tromboembolismo pulmonar de aspecto agudo apical del lóbulo superior derecho, sin signos de sobrecarga ventricular derecha. Neumonía multifocal extensa, con patrón altamente sugerente de Covid 19.